Informe de TC de tórax
Antecedentes clínicos: Neoplasia pulmonar operada en enero de 2015. Control de nódulos pulmonares.
Hallazgos: Los pequeños nódulos y opacidades nodulares bilaterales no presentan cambios de morfología ni tamaño. No se identifican nódulos sospechosos. Lobectomía superior izquierda. Banda atelectásicas en el lóbulo medio y anteriores en el lóbulo inferior izquierdo. No se observa derrame pleural. Aorta de trayecto y calibre normal. Arteria pulmonar de calibre conservado. Corazón normal. Leve cantidad de líquido pericárdico. Linfonodos hiliares y mediastínicos de tamaño normal. Estructura ósea sin lesiones.
Impresión: Pequeños nódulos y opacidades nodulares pulmonares sin variaciones.